Tomografía computada de tórax
Hallazgos: Árbol tráqueo-bronquial principal permeable. Grandes vasos mediastínicos de trayecto y calibre normal. Aorta con calcificaciones parietales. Pulmones bien insuflados, con algunas áreas de atenuación en vidrio esmerilado ubicadas bilateralmente en los lóbulos superiores y en parte del segmento posterior del LII. y alguno pequeños focos de condensación ubicados preferentemente en el pulmón derecho. En ambos pulmones se observa algunos nódulos menores de 3 mm de diámetro de naturaleza indeterminada. A nivel del tercio medio del hemitorax derecho, se observa una masa paravertebral, de 1.1 x 3.8 x 3.9 cm. No se observa derrame pleural. No se observa linfonodos mediastínicos aumentados de tamaño. Linfonodos calcificados hiliares derechas. Corazón de tamaño normal.
Impresión: Imagen compatible con neumonia multifocal. Masa paravertebral derecha. Nódulos pulmonares inespecíficos. Ateromatosis aórtica.